TOMOGRAFÍA COMPUTADA DE TÓRAX

HALLAZGOS:
Examen técnicamente adecuado, con buena opacificación de la arteria pulmonar y sus ramas. Defectos de llenado no oclusivos en la periferia de arteria interlobar izquierda y lingular cuyos bordes tienen ángulos agudos con la pared, y otros parciales y centrales de la rama segmentaria anteromedial del LII y subsegmentaria basal posterior del LID. Tronco de la arteria pulmonar mide 25 mm. Cámaras cardíacas de tamaño normal. Relación ventricular conservada. Pericardio fino. Grandes vasos mediastínicos de trayecto y calibre normal. No se observa adenopatías mediastínicas. Superficies pleurales sin alteraciones. Vía aérea central permeable. Foco de condensación periférico en segmento anteromedial del LII, que contacta pleura y cisura. No se observa nódulos sospechosos. Esqueleto torácico sin lesiones de aspecto agresivo.

IMPRESIÓN:
Tromboembolismo pulmonar no oclusivo lobar inferior izquierdo y subsegmentario basal derecho, de aspecto agudo y sin signos de sobrecarga derecha. Foco de condensación anteromedial del lóbulo inferior izquierdo sugerente de infarto.